TC de tórax
Descripción de hallazgos: Examen técnicamente adecuado, con buena opacificación de la arteria pulmonar y sus ramas. No se observan defectos de llene en el árbol arterial pulmonar compatibles con trombos. Tronco de la arteria pulmonar de 28 mm de diámetro. Catéteres venosos yugulares, el izquierdo con extremo distal en vena innominada y el derecho en vena cava superior. Sonda enteral con extremo distal en fondo gástrico. Cámaras cardiacas de tamaño conservado, con relación VD/VI < 1. Grandes vasos mediastínicos permeables y de calibre normal. Placas de ateroma aórticas y en tronco braquiocefálico derecho. Adenopatía subcarinal de 15 mm e hiliar derecha de 14 mm. Se ha agregado leve derrame pleuralbilateral. Bocio multinodular intratorácico sin cambios. Árbol traqueo-bronquial principal permeable. Tubo traqueal con extremo distal insinuado a bronquio fuente izquierdo. Disminución significativa de extensión y densidad de las condensaciones y opacidades en vidrio esmerilado de lóbulos superiores, LM y língula visibles previamente. Mayor extensión de las atelectasias de lóbulos inferiores. Cambios fibróticos sin variaciones significativas. Han aparecido opacidades nodulares centrolobulillares en vidrio esmerilado en segmentos anterior y posterior del LSD y lateral del LID. Resto sin cambios.
Impresión: Sin evidencia de tromboembolismo pulmonar. Se han agregado nuevas opacidades nodulares centrolobulillares derechas y leve derrame pleural bilateral, que pueden estar en contexto de sobreinfección. Disminución de extensión y densidad de los focos neumónicos de segmentos medio-superiores visibles previamente, y mayor extensión del componente atelectásico de lóbulos inferiores. Tubo traqueal en posición baja. Resto sin cambios.